TOMOGRAFÍA COMPUTADA DE TÓRAX
ANTECEDENTES: Obstrucción intestinal. No se cuenta con tomografía de 16 de septiembre de 2017.
HALLAZGOS: Vía aérea principal permeable. No se observa focos de condensación ni nódulos sospechosos. Atelectasia parcial de los lóbulos inferiores, mayor a derecha. Leve derrame pleural bilateral. Corazón de tamaño normal. No se observa derrame pericárdico. Engrosamiento parietal circunferencial del arco aórtico y de los troncos supraaórticos, especialmente de la arteria carótida común izquierda, se extiende hacia a craneal, disminuyendo levemente el calibre en el lumen de este último vaso, asociado a aumento de atenuación del tejido adiposo adyacente. Calcificaciones parietales aórticas. No se observa adenopatías mediastínicas. Pequeñas adenopatías cervicales inferiores izquierdas hasta 11 mm. Hernia hiatal por deslizamiento, con ascenso del fondo gástrico. El tórax. Sonda enteral avanzada a estómago. Esqueleto torácico sin lesiones destructivas.
IMPRESIÓN DIAGNÓSTICA: Cambios inflamatorios parietales del arco aórtico y de troncos supraaórticos, con mayor compromiso de la AC común izquierda, compatibles con vasculitis de grandes vasos. Leve derrame pleural bilateral. Hernia hiatal. Pequeñas adenopatías cervicales inferiores izquierdas.